Informe de TC de tórax
Hallazgos: Árbol traqueo-bronquial principal permeable. No se observan imágenes de condensación ni nódulos pulmonares sospechosos. Superficies pleurales y pericardio sin alteraciones. Corazón de tamaño normal. Grandes vasos mediastínicos de trayecto y calibre normales. No se observan linfonodos mediastínicos mayores a 10 mm. Tiroides de tamaño normal. Leves cambios degenerativos de la columna dorsal. Nódulos de mama derecha de 14 y 8 mm hacia los cuadrantes externos.
Impresión: Nódulos mamarios. Resto del estudio sin hallazgos significativos